HALLAZGOS: Adecuada opacificación del tronco de la arteria pulmonar. Tronco pulmonar, ramas principales y segmentarias permeables, sin defectos de llenado. El tronco de la arteria pulmonar mide 2 cm. Corazón de tamaño normal. Relación VD / VI menor a 1. Aorta y vena cava de trayecto y calibre normal. Árbol tráqueo-bronquial principal permeable. Pulmones sin sombras de condensación ni nódulos. No se observa derrame pleural ni neumotórax. Pequeña banda atelectásica lineal basal derecha. No se observa linfonodos mediastínicos aumentados de tamaño.
IMPRESIÓN DIAGNÓSTICA: Examen negativo para TEP.